Antecedentes:
Cáncer de ovario. Se cuenta con tomografía de junio de 2018.

Hallazgos:
Vía aérea principal permeable. No se observa focos de condensación. Pequeños nódulos bilaterales adosados a la superficie pleural, el mayor de 5 mm en el segmento basal anteromedial del lóbulo inferior izquierdo, que ya estaban presentes y no han variado. No se observa otros nódulos. No se observa derrame pleural ni neumotórax. Grandes vasos mediastínicos permeables y de calibre normal. Corazón de tamaño normal. No se observa adenopatías. Esqueleto torácico sin lesiones destructivas.

Impresión:
Sin evidencias de diseminación secundaria.